Hallazgos: Árbol traqueo bronquial principal permeable, escasos divertículos traqueo bronquiales. Pulmones de volumen y arquitectura normal, atelectasia subsegmentaria comprometiendo segmento basal lateral del lóbulo inferior izquierdo, escasa opacidades de impactación mucosa en segmento basal medial del lóbulo inferior izquierdo. No observo lesiones pulmonares nodulares o cavitadas. Corazón y vasos del mediastino de calibre y trayecto normal, no hay adenopatías mediastínicas. Las imágenes del abdomen superior muestran disminución de la densidad del hígado.
Impresión: Atelectasia y pequeños focos de impactación mucosa en el lóbulo inferior izquierdo. Esteatosis hepática.